Hallazgos: Árbol traqueo bronquial principal permeable. Pulmones adecuadamente insuflados, sin imágenes de condensación. Aumento de tamaño de los nódulos pulmonares. A modo de ejemplo un ubicado en el segmento apical del LSD actualmente mide 8 mm (imagen 76) (previo 5 mm), otro en el segmento apicoposterior del LSI mide 6 mm (imagen 66) (previo 3 mm), el del segmento medial del LM mide 8 mm (imagen 162) (previo 6 mm) y el de mayor tamaño en segmento basal medial del lóbulo inferior derecho que mide 13 mm (imagen 261) (previo 9 mm). Ha aparecido un nódulo sólido de 4 mm en el segmento medial del LM (imagen 230), otro de 3 mm en el segmento apical del LSD (imagen 60) y otro de 2 mm en el apicoposterior del LSI (imagen 85). No se observa derrame pleural ni pericárdico. Corazón de tamaño normal. Grandes vasos mediastínicos de calibre y trayecto normales. Defecto de llenado central en la rama arterial para el segmento medial del LID. Reservorio de quimioterapia en región pectoral derecha, con extremo distal del catéter en unión cavo-atrial. No se observan linfonodos mediastínicos ni axilares. Al menos 6 adenopatías en cadena mamaria interna derecha, de hasta 13 mm. Pequeño nódulo denso de 7 mm en tejido mamario izquierdo, sin cambios. Esqueleto torácico sin lesiones de aspecto agresivo.
Impresión: Tromboembolismo pulmonar segmentario basal medial derecho, de aspecto agudo y sin signos de sobrecarga derecha. Progresión de tamaño y número de los nódulos pulmonares metastásicos bilaterales. Progresión de tamaño y número de las adenopatías en cadena mamaria interna derecha.